TC de tórax

Descripción de hallazgos:
Vía aérea principal permeable. Leve ascenso del hemidiafragma derecho. Opacidades parenquimatosas de densidad heterogénea, con áreas hipodensas, de base pleural en la periferia del lóbulo superior derecho. Bandas atelectásicas en el lóbulo inferior derecho. No se observa neumotórax. Leve derrame pleural derecho. Aorta torácica de calibre normal. Tronco de la arteria pulmonar mide 29 mm. Defectos de llene endoluminales en ramas segmentarias del lóbulo inferior derecho, compatible con trombos. Corazón de tamaño normal. Linfonodos mediastínicos de tamaño normal. Aumento difuso del tamaño de la glándula tiroides. Alteración difusa de la densidad del esqueleto torácico, concordante con diagnostico de referencia. Catéter venoso yugular derecho con extremo en vena cava superior, adyacente al cual se identifica una imagen hipodensa sugerente de trombos.

Impresión:
Opacidad heterogénea pulmonar derecha, compatible con infarto pulmonar. Posible tromboembolismo pulmonar segmentario en lóbulo inferior derecho. Trombosis adyacente al catéter en vena cava superior. Leve derrame pleural derecho. Alteración difusa de la densidad del esqueleto torácico, compatible con diagnostico de referencia. Bocio difuso.